HALLAZGOS:
Adecuado contraste de la arteria pulmonar pero insuficiente opacificación del territorio arterial pulmonar distal. En estas condiciones, no se identifica defectos de llene sugerentes de tromboembolismo. Tronco de la arteria pulmonar de calibre normal. Líquido laminar pleural derecho. Tráquea y bronquios de calibre normal, permeables. Atelectasia con importante disminución de volumen del lóbulo medio y parcial del lóbulo inferior derecho. Pequeña banda atelectásica en língula y en segmentos basal antero medial y basal posterior del lóbulo inferior izquierdo. Ascenso del hemidiafragma derecho asociado. No se identifican áreas de condensación ni nódulos sospechosos. Corazón levemente aumentado de tamaño, con relación VD/ VI menor de 1. Aorta de calibre y trayecto normales. No se identifica adenopatías mediastínicas ni axilares. Linfonodos hiliares derechos de hasta 9 mm. Pequeña hernia hiatal por deslizamiento. No se identifica lesiones óseas.

IMPRESIÓN DIAGNÓSTICA:
Examen sin evidencias de tromboembolismo pulmonar. Atelectasia de lóbulo medio y parcial del lóbulo inferior derecho. Cardiomegalia leve.